HALLAZGOS:
Tráquea y bronquios principales permeables. Parénquima pulmonar de estructura normal, sin focos de consolidación. Nódulo de 2 mm en segmento lateral del lóbulo medio. Nódulo de 5 mm en el segmento posterior del lóbulo inferior derecho. Grandes vasos de configuración y calibre conservado. Corazón de tamaño normal. Linfonodos mediastínicos sin alteraciones. Linfonodos axilares aumentados de tamaño, el mayor de ellos de 15 mm.

IMPRESIÓN:
Pequeños nódulos pulmonares derechos de naturaleza indeterminada. Adenopatías axilares izquierdas.